Informe de TC de tórax

Hallazgos:
Árbol traqueobronquial permeable. Engrosamiento bronquial hasta bronquios segmentarios. Enfisema centrolobulillar moderado y paraseptal leve de predominio apical. No se observan focos de condensación ni nódulos sospechosos. Nódulo puntiforme calcificado en segmento anterior del lóbulo superior derecho (imagen 131). Atelectasias subsegmentarias basales izquierdas. Superficies pleurales y pericardio sin alteraciones. Se ha resuelto el derrame y engrosamiento pleural. Corazón de tamaño normal Grandes vasos mediastínicos de calibre y trayecto conservado. Linfonodos mediastínicos de tamaño normal. Esqueleto torácico sin lesiones destructivas evidentes. Dudoso engrosamiento de la pared esofágica en su tercio inferior.

Impresión:
Enfisema pulmonar moderado. Dudoso engrosamiento del esófago distal. De estimarse necesario considerar evaluar dirigidamente.